Descripción de hallazgos:
Neumonía lóbulo inferior izquierdo, mieloma múltiple. Hallazgos. Tráquea y bronquios fuentes permeables. El bronquio lobar inferior izquierdo se encuentra obliterado por contenido hipodenso. Condensación y atelectasia que compromete todo el lóbulo inferior izquierdo. También se observa área de vidrio esmerilado y relleno alveolar en el segmento apicoposterior de lóbulo superior izquierdo. Foco de relleno alveolar periférico en el segmento posterior del lóbulo superior derecho asociado a nódulos centrolobulillares en dicho lóbulo. Derrame pleural laminar bilateral. Grandes vasos mediastínicos de calibre conservado. Corazón de tamaño conservado. No se observa derrame pericárdico. No se observa adenopatías mediastínicas. Alteración difusa de la densidad ósea, con múltiples lesiones osteolíticas, fractura del cuerpo esternal, fracturas costales bilaterales en distintas etapas de evolución y acuñamientos vertebrales multisegmentarios.

Impresión diagnóstica:
Neumonía bilateral, con signos de obstrucción bronquial en lóbulo inferior izquierdo. Derrame pleural laminar bilateral. Los hallazgos descritos en el esqueleto torácico impresionan en contexto de mieloma.